Informe de TC de tórax

Hallazgos:
Traquea y bronquios principales permeables. No se observan nódulos ni focos de condensación. Vasos mediastínicos de calibre conservado. No se observan linfonodos mediastínicos, hiliares ni parietales aumentados de tamaño. Corazón de tamaño normal. No se observa derrame pleural ni pericárdico. Engrosamiento pleural de aspecto nodular de 17 mm. de contornos bien definidos, de aspecto no agresivo. Estructura ósea sin hallazgos significativos.

Impresión:
Engrosamiento nodular pleural izquierdo de naturaleza indeterminada. Se sugiere control.